INFORME DE TC DE TÓRAX
DESCRIPCIÓN DE HALLAZGOS: Vía aérea permeable. Focos de vidrio esmerilado de predominio peribroncovascular en los lóbulos superiores y en menor número los lóbulos inferiores y lóbulo medio, compatible con neumonía viral. Bandas atelectásicas subsegmentarias a los lóbulos inferiores. Nódulo de 6 mm en el lóbulo medio (imagen 201). No se observan derrame pleural. Grandes vasos de trayecto y calibre normal. Corazón de tamaño normal. Linfonodos hiliares y mediastínicos sin alteraciones. Esófago de grosor conservado. Estructura ósea sin lesiones. Esteatosis hepática difusa.
IMPRESIÓN DIAGNÓSTICA: Hallazgos concordantes con neumonía por coronavirus.